TC de tórax

Hallazgos:
Vía aérea principal permeable. Engrosamiento bronquial difuso y leve dilatación en segmentos anteriores de ambos lóbulos superiores. Se instalado un tubo de drenaje pleural basal derecho. Sonda enteral con extremo distal infradiafragmático. Persistencia de extenso foco de condensación del lóbulo inferior derecho, con aumento de las burbujas y mejor delimitación del área hipodensa en su espesor, con aspecto de absceso. En la base pulmonar izquierda ha agregado otro foco de condensación, con realce menor del parénquima pulmonar y de aspecto heterogéneo. Si bien han disminuido algunos focos de condensación y parcialmente de los nódulos centrolobulillares en el lóbulo superior derecho, han aparecido opacidades en vidrio esmerilado en el segmento apicoposterior del LSI. El resto del lóbulo inferior derecho, se encuentra atelectasiado. Algunas bandas atelectásicas bilaterales. Moderado hidroneumotórax derecho que muestra signos de loculación, con una colección hidroaérea de mayor tamaño en el aspecto medial del tercio medio del campo pulmonar derecho. Asocia realce liso de las hojas pleurales. Leve derrame pleural izquierdo. Corazón de tamaño normal. Pericardio sin derrame. Ateromatosis coronaria, aórtica y de troncos supraaórticos. Adenopatías mediastínicas, hiliares, paracardíacas y en cadena mamaria interna, con la de mayor tamaño subcarinal, sin cambios significativos. No se observa lesiones óseas traumáticas ni destructivas. Resto del estudio sin cambios.

Impresión diagnóstica:
Focos de condensación y en vidrio esmerilado multifocales bilaterales de aspecto inflamatorio infeccioso, con imagen sugerente de abscedación en el lóbulo inferior derecho. Moderado hidroneumotórax derecho con signos de loculación. Leve derrame pleural izquierdo. Resto del estudio sin cambios significativos.